HALLAZGOS:
Árbol traqueobronquial principal permeable. No se observan focos de condensación. Nódulo pulmonar sólido redondeado, de bordes bien definidos, que mide 12 mm en el segmento anterior del lóbulo superior izquierdo (imagen 103). Cuatro nódulos sólidos poligonales subpleural y pericisurales derechos de hasta 4 mm, con características de linfonodos intrapulmonares (imágenes 44, 130, 131 y 146). No se observa derrame pleural.. Pericardio fino. Corazón de morfología y tamaño normal. Ateromatosis cálcica de las arterias coronarias. Grandes vasos mediastínicos de trayecto calibre conservados. Finas placas de ateroma calcificadas en el arco aórtico y origen de tronco braquiocefálico derecho. No se observan adenopatías hiliares, mediastínicas ni axilares. No se evidencia lesiones óseas traumáticas ni infiltrativas en el esqueleto torácico.

IMPRESIÓN DIAGNÓSTICA:
Nódulo pulmonar de naturaleza indeterminada, considerar complementar estudio con PET CT o bien control con TC en 3 meses. Ateromatosis aortocoronaria.